Hallazgos:
Árbol traqueo bronquial permeable. Pulmones adecuadamente insuflados. No se observan imágenes de condensación ni nódulos. Superficies pleurales y pericardio sin alteraciones. Corazón de tamaño normal. Grandes vasos mediastínicos son de trayecto y calibre normal. Catéter con reservorio con extremo distal en vena cava superior. No se observan linfonodos mediastínicos aumentados de tamaño. Esqueleto torácico sin lesiones.

Impresión:
Examen sin signos de diseminación intratorácica de su patología de base.